Tomografía computada de tórax

Hallazgos:
Tráquea y bronquios principales, permeables. Corazón de tamaño normal. No se observa derrame pericárdico. Aorta y ramas supra aórticas principales de calibre conservado. Linfonodos mediastínicos sin alteraciones. No observo focos de condensación. Nódulo en vidrio esmerilado de 8 mm en el segmento superior del lóbulo inferior izquierdo. Opacidad en vidrio esmerilado focal en el segmento medial del lóbulo medio. No observo derrame pleural ni neumotórax. El examen en ventana ósea no evidencia hallazgos relevantes que consignar. Esófago dilatado, con contenido hidroaéreo.

Impresión diagnóstica:
Nódulo en vidrio esmerilado en el segmento superior del lóbulo inferior izquierdo. Dilatación difusa del esófago, que pudiese estar en el contexto de su diagnóstico de derivación. Opacidad en vidrio esmerilado en el lóbulo medio, posiblemente inflamatorio